Hallazgos: Se logra adecuado contraste a nivel de arteria pulmonar y ramas segmentarias El lumen de la arteria del LID en su aspecto distal y de las respectivas arterias segmentarias y subsegmentarias basales anterior, lateral y posterior se encuentra ocupado por defectos de llene hipodensos centrales, asociado a aumento del calibre de los vasos, compatible con trombosis de aspecto reciente. Otro defecto similar en la rama del segmento medial del lóbulo medio Arteria pulmonar a nivel de la bifurcación y el resto de los vasos mediastínicos son de calibre y trayecto normales. Cámaras cardíacas de tamaño normal, sin desviación de septo y con relación VD/VI menor a 1. Árbol tráqueo-bronquial principal permeable. No se observa focos de condensación ni nódulos pulmonares sospechosos. Mínimoe enfisema pulmonar centrilobulillar en los lóbulos superiores. Algunas bandas atelectásicas en lóbulos inferiores. No se observa derrame pleural ni pericárdico. No se identifica adenopatías mediastínicas. Probable foco de enostosis en el arco lateral de la cuarta costilla izquierda. No se identifica lesiones óseas torácicas traumáticas o destructivas. Nódulo ovalado bien definido de densidad adiposa en músculo de la región escapular derecha, posiblemente lipoma. Quiste simple de 8 mm en el segmento VIII hepático.
Impresión: Signos de tromboembolismo pulmonar derecho de aspecto reciente, según lo descrito, sin signos de sobrecarga del ventrículo derecho. Mínimo enfisema pulmonar.